TC DE TÓRAX
HALLAZGOS: Árbol tráqueo-bronquial principal permeable. Grandes vasos mediastínicos de trayecto y calibre normal. Placas ateromatosas calcificados en aorta. Numerosos nódulos pulmonares bilaterales, muchos de los cuales han aumentado de tamaño con respecto a examen previo. Un nódulo lingular que media 1,7 cm mide 2,3 cm. Uno del lobulo medio que media 1,6 cm, mide 2,1 cm.; uno del segmento basal medial de lobulo inferior derecho que media 1,5 cm mide 2 cm. La mayoría de los restantes nódulos pulmonares de menor tamaño, también han experimentado crecimiento. Ha aparecido un nódulo en el segmento basal lateral del lobulo inferior izquierdo que alcanza un diámetro de 28 mm Persisten opacidades en vidrio esmerilado periférico subpleurales y engrosamientos reticulares intralobulillares sin variaciones. No se observa derrame pleural. Leve aumento de adenopatías mediastínicas aortopulmonares, subcarinales y prevasculares. Corazón de tamaño normal.
IMPRESIÓN: Control de cáncer de mama, que muestran una progresión de su enfermedad metastásica Adenopatías mediastínicas con leve aumento de su tamaño Enfermedad intersticial difusa, sin variaciones Ateromatosis cálcica de la aorta.